Descripción de hallazgos:
Árbol traqueo bronquial principal permeable. Persisten múltiples nódulos pulmonares bilaterales. En comparación a control de julio 2013, presentan disminución de tamaño, actualmente el mayor de hasta 1,1 cm en segmento basal posterior del lóbulo inferior derecho, que en control 2013 media 1.45 cm. No se observan focos de condensación, derrame pleural, ni neumotórax. Corazón de tamaño normal. Grandes vasos mediastínicos de calibre y trayecto conservado. Ateromatosis aortica. Masa cervical inferior izquierda y lesiones nodulares tiroideas descritas en estudios previos, se mantienen sin cambios significativos. Persisten lesiones escleróticas en cuerpo vertebral de C7 y L1, de similares características.

Impresión diagnóstica:
Disminución de nódulos pulmonares bilaterales, en comparación al primer control del 2013. Lesión cervical izquierda sin cambios significativos. Lesiones escleróticas vertebrales estables. Ateromatosis aortica.